INFORME DE TC DE TÓRAX

DESCRIPCIÓN DE HALLAZGOS:
Se logra adecuado contraste a nivel de arteria pulmonar y ramas segmentarias. Múltiples defectos de llene sugerentes de trombos, en la rama interlobar derecha, y rama descendente izquierda, ramas del segmento anterior del LSD, segmento medial del lóbulo medio, segmentos posterior y lateral del lóbulo inferior derecho, segmentos ápicoposterior y anterior del lóbulo superior izquierdo y anteromedial y posterior del lóbulo inferior izquierdo. Arteria pulmonar a nivel de la bifurcación de calibre normal, mide 26 mm. Cámaras cardiacas de tamaño normal, sin desviación de septo y con relación VD/VI menor a 1. Árbol tráqueo-bronquial principal permeable. Grandes vasos mediastínicos de trayecto y calibre normal. Pulmones bien insuflados, sin imágenes de condensación. Nódulo pulmonar sólido de 6 mm en el segmento posterior del LID. No se observa derrame pleural. No se observa linfonodos mediastínicos aumentados de tamaño. Gran hernia hiatal por deslizamiento.

IMPRESIÓN:
Tromboembolismo pulmonar multisegmentario, sin signos de sobrecarga ventricular derecha. Nódulo pulmonar en el segmento posterior del LID indeterminado. Gran hernia hiatal por deslizamiento.